TC de tórax

Descripción de hallazgos:
Árbol traqueo-bronquial principal permeable. Pulmón izquierdo con múltiples opacidades en vidrio esmerilado, parchadas, de distribución periférica y de predominio en lóbulo superior, que en este contexto pueden corresponder a focos de contusión pulmonar. En el segmento anterior del LSI, subpleural, se identifica una imagen hipodensa redondeada compatible con un neumatocele o un pequeño foco de laceración pulmonar. Opacidades subpleurales bilaterales en áreas de decúbito, posiblemente hipoventilatorias. Neumotórax leve izquierdo, más evidente en las áreas anteriores y mediales. Pericardio y superficie pleural derecha sin alteraciones. Corazón de tamaño normal. Grandes vasos mediastínicos de trayecto y calibre normales. No se observan linfonodos mediastínicos aumentados de tamaño. Esqueleto torácico sin lesiones.

Impresión:
Opacidades pulmonares izquierdas compatibles con focos de contusión pulmonar. Lesión subpleural en el LSI sugerente de neumatocele o un foco de laceración pulmonar. Leve neumotórax izquierdo.